Informe de TC de tórax

Hallazgos:
Árbol traqueo-bronquial principal permeable. Tubo traqueal ubicado a 58 mm de la carina. Con párrafo ocupación por material de baja densidad, posiblemente contenido mucoso en todo bronquios segmentarios de la pirámide basal del lóbulo inferior izquierdo. Focos de condensación-atelectasia en segmentos basales de los lóbulos inferiores y segmento apical del lóbulo inferior derecho. No se observan nódulos sospechosos. Superficies pleurales y pericardio sin alteraciones. Corazón de tamaño normal. Grandes vasos mediastínicos de trayecto y calibre normales. Catéter venoso nodular derecho con extremo distal en vena cava superior. No se observan ganglios mediastínicos aumentados de tamaño. Esqueleto torácico sin lesiones traumáticas ni destructivas. Sonda enteral con extremo distal en estómago.

Impresión:
Focos de condensación-atelectasia en segmentos basales de los lóbulos inferiores y apical del lóbulo inferior derecho. Extensa impactación mucosa en bronquios para lóbulo inferior izquierdo.